HALLAZGOS:
Se obtiene contraste adecuado de la arteria pulmonar y sus reamas. Tronco de la arteria pulmonar de calibre normal. Pequeños defectos de llene parcialmente oclusivos en rama interlobar derecha con extensión hacia ramas segmentarias del lóbulo inferior y lóbulo medio. Pequeño defecto de llene en rama segmentaria basal posterior del LII. Cámaras cardiacas de tamaño normal. Relación VD/VI menor a 1. Árbol tráqueo-bronquial principal permeable. Aorta de trayecto y calibre normal. Pulmones bien insuflados, sin imágenes de condensación ni nódulos. No se observa derrame pleural. No se observa linfonodos mediastínicos aumentados de tamaño.

IMPRESIÓN DIAGNÓSTICA:
Tromboembolia pulmonar, sin signos de sobrecarga de VD.